Tomografía computada de tórax

Hallazgos:
Árbol traqueo bronquial principal permeable. Nódulos sólidos de hasta 5 mm en lóbulo superior izquierdo, sin cambios respecto a examen previo. Nódulos calcificados de 5 mm en lóbulos medio e inferior izquierdo, sin cambios respecto a examen previo. Bandas atelectásicas en lóbulos superior e inferior izquierdos. Grandes vasos mediastínicos de calibre y trayecto conservado. Linfonodos mediastínicos menores de 10 mm. Adenopatías calcificadas mediastinicas y en hilio izquierdo. Corazón de tamaño normal. Superficies pleurales y pericárdica sin alteraciones. No se observa derrame pleural. Esqueleto torácico sin alteraciones.

Impresión:
Nódulos pulmonares de naturaleza indeterminada, sin cambios significativos respecto a examen previo. Nódulos pulmonares y adenopatías mediastinicas calcificados, sugerentes de enfermedad granulomatosa antigua.